Tomografía computada de tórax

Hallazgos:
Cambios postquirúrgicos en segmento torácico descendente y abdominal, con prótesis aórtica y by-pass aortofemoral izquierdo, permeables, sin signos de extravasación del medio de contraste periprotésico. La prótesis aórtica muestra calcificaciones parietales y una leve angulación, que no ha variado significativamente y cuyo lumen impresiona de amplitud suficiente. La aorta torácica presenta un calibre normal y que no ha variado respecto a controles previos. Tampoco se han agregado signos sugerentes de disección ni hematomas murales. En el aspecto posterior de la aorta inmediatamente distal a la angulación, emerge el by-pass aorto-femoral izquierdo, el cual se observa permeable y de calibre conservado en su recorrido torácico. Las medidas de la aorta torácica son las siguientes: Anillo valvular aórtico 29 x 21 mm. Senos de Valsalva 40 x 41 x 41 mm Unión sino tubular 29 x 28 mm. Aorta tubular ascendente 37 x 37 mm. Aorta ascendente distal 37 x 37mm. Cayado aórtico 27 x 32mm. Istmo 26 x 28 mm Prótesis proximal en aorta descendente 33 x 33 mm. Prótesis aórtica distal 27 x 33 mm. Las medidas no han variado significativamente respecto del control previo. Troncos vasculares supraaórticos permeables, sin cambios. Corazón de tamaño normal. Calcificaciones coronarias. Arteria pulmonar de calibre normal Tráquea y bronquios de calibre normal. Escasas secreciones traqueales. No se observan focos de condensación ni nódulos pulmonares sospechosos. Banda atelectásicas en língula y lóbulo inferior izquierdo, sin cambios. No se observa derrame pleural ni pericárdico. Linfonodos mediastínicos de tamaño normal. Esqueleto torácico sin lesiones agresivas. Hernia hiatal deslizamiento.

Impresión diagnóstica:
Control disección aórtica operada, sin evidencias de complicación. By-pass aortofemoral izquierdo permeable en su segmento torácico. Ateromatosis aortocoronaria. Hernia hiatal.